INFORME DE TC DE TÓRAX

HALLAZGOS:
Tráquea y bronquios principales permeables. Pulmones adecuadamente insuflados, sin focos de condensación. Nódulo de 4 mm en el lóbulo superior derecho (imagen 84). Nódulo de 3 mm en el lóbulo medio (imagen 147). Otro nódulo de 3 mm en la língula (imagen 153). Pleura y pericardio sin alteraciones. Corazón de tamaño normal. Grandes vasos mediastínicos de calibre normal. No se observan linfonodos mediastínicos e hiliares mayores a 10 mm. Esqueleto torácico sin lesiones óseas destructivas ni traumáticas.

IMPRESIÓN:
Pequeños nódulos pulmonares de naturaleza indeterminada.